TC de tórax
Hallazgos: Árbol traqueo-bronquial principal permeable. Engrosamiento bronquial bilateral. Lesión masiforme en la língula de 28 x 28 y 36 mm en sus ejes tranversos principales y sagital respectivamente, de contornos lobulados, que contacta el pericardio, no identificando un plano de clivaje definido. Nódulos sólidos bilaterales, que no estaban presentes en estudio previo, p.ej. los de mayor tamaño de 7 mm en el lóbulo inferior derecho (imagen 215), de 6 mm en el lóbulo superior derecho (imagen 97) y otro de 4 mm en lóbulo superior izquierdo (imagen 137) Existen algunos otros nódulos que no muestran variación significativa respecto al estudio previo (p.ej. imagen 143 en lóbulo superior derecho). Masa - conglomerado adenopático de localización prevascular - paraaórtica izquierda de hasta 52 mm de diámetro máximo, con centro hipodenso de aspecto necrótico y otras numerosas adenopatías hiliares izquierdas de hasta 20 mm, paratraqueales y cervicales bajas izquierdos y otras pequeñas hiliares y paratraqueal inferior derechas de 11 mm, de similares características. Las adenopatías hiliares izquierdas determinan estenosis de ramas de la vena pulmonar superior. En región cervical izquierda baja se alcanza a visualizar la lesión masiforme - conglomerado adenopático de centro necrótico con extensión al mediastino ya conocida. Enfisema centrolobulillar confluente con alteración de la arquitectura pulmonar y paraseptal leve, de predominio en lóbulos superiores. Opacidad en vidrio esmerilado basal posterior izquierda asociada a leve derrame pleural ipsilateral. Corazón de tamaño normal. Pericardio en contacto con la masa lingular, que impresiona infiltrarla. Se asocia a derrame pericárdico leve. Leve dilatación de la aorta ascendente, que alcanza 43 mm. Los restantes segmentos de aorta torácica son de calibre normal, con algunas placas ateromatosas hipodensas. Tronco de la arteria pulmonar de calibre normal. Esqueleto torácico sin lesiones infiltrativas evidentes. Cambios degenerativos en columna dorsal. Hemangioma en cuerpo vertebral dorsal bajo, sin cambios. Múltiples fracturas costales bilaterales, algunas en dos partes y otras con signos de pseudoartrosis. Pequeño nódulo tiroideo derecho hipodenso.
Impresión diagnóstica: Masa lingular de aspecto neoplásica con signos sugerentes de infiltración del pericardio, posiblemente un primario pulmonar. Múltiples adenopatías mediastínicas e hiliares bilaterales y conglomerados adenopáticos en mediastino y región cervical izquierda. Han aparecido nódulos sólidos, de naturaleza indeterminada, aunque dado los restantes hallazgos pudieran corresponder a metástasis. Leve derrame pericárdico y pleural izquierdo. Opacidad en vidrio esmerilado basal posterior izquierda, que se sugiere controlar. Enfisema pulmonar. Ateromatosis aórtica y dilatación de aorta ascendente. Nódulo tiroideo derecho.